ANTECEDENTES CLÍNICOS: Control linfoma no Hodgkin.
HALLAZGOS: Tráquea y bronquios permeables. No se observan focos de condensación o nódulos sospechosos. No se observa derrame pleural. Aorta torácica y arteria pulmonar de calibre conservado. Corazón de tamaño normal. No se observan adenopatías hiliares o mediastínicas. Disminución de calibre del tronco venoso braquiocefálico derecho. Vía venosa en vena cava superior. Linfonodos cervicales inferiores y axilares normales. Estructura ósea sin lesiones destructivas o infiltrativas.
IMPRESIÓN DIAGNÓSTICA: Examen sin hallazgos significativos.